TC DE TÓRAX

HALLAZGOS:
Examen técnicamente adecuado, con buena opacificación de la arteria pulmonar y sus ramas. No se observa defectos de llene en el árbol arterial pulmonar compatibles con trombos. Tronco de la arteria pulmonar de 25 mm de diámetro. Cámaras cardiacas de tamaño conservado, con relación VD/VI < 1. Restantes vasos mediastínicos sin alteraciones. No se observa linfonodos mediastínicos aumentados de tamaño. Superficies pleurales y pericardio sin alteraciones. Árbol traqueo-bronquial principal permeable. Pulmones sin imágenes de condensación ni nódulos sospechosos. Leve enfisema paraseptal en lóbulos superiores. Esqueleto torácico sin lesiones efectivas. Imagen hipodensa bien delimitada de 10 mm en el aspecto anterior del cuerpo vertebral de T3, de margen esclerótico, de aspecto no agresivo. Pequeña lesión focal hipodensa de 7 mm en el segmento hepático 4, inespecífica. Imágenes densas adyacentes a la cola pancreática.

IMPRESIÓN:
Examen sin evidencia de tromboemboembolismo pulmonar. Leve enfisema pulmonar.